Tomografía computada de tórax

Antecedentes clínicos:
Nódulo pulmonar en estudio. Se compara con tomografía de mayo de 2017.

Hallazgos:
Vía aérea principal permeable. Mínima dilatación bronquial periférica bibasal. No se observa focos de condensación ni nódulos pulmonares sospechosos de este control. Banda parenquimatosa cicatricial en el segmento superior del lóbulo inferior izquierdo. No se identifica derrame pleural, superficie pleural lisa. Leve ascenso del hemidiafragma izquierdo. Grandes vasos mediastínicos de calibre conservado. Calcificaciones parietales en la aorta. Corazón de tamaño normal. Marcapasos en regiones pectorales, con extremos de electrodos (4) en aurícula y ventrículo derechos, no se observa derrame pericárdico. Linfonodos mediastínicos de tamaño normal, algunos calcificados. Esqueleto torácico sin lesiones de tipo infiltrativo.

Impresión:
Sin hallazgos de significado patológico específico.